Descripción de hallazgos: Examen técnicamente adecuado, con buena opacificación de la arteria pulmonar y sus ramas. No se observan defectos de llene en el árbol arterial pulmonar compatibles con trombos. Tronco de la arteria pulmonar de 23 mm de diámetro. Cámaras cardiacas de tamaño conservado, con relación VD/VI < 1. En comparar a examen previo se observa disminución de neumotórax libre derecho y de derrame pleural tabicado ipsilateral, el que actualmente es leve. Persiste atelectasia del lóbulo inferior derecho. Ascenso gástrico por el mediastino posterior con sonda enteral en su interior. Fístula cutánea, ya descrita en exámenes previos que se extiende desde el estómago ascendido, hasta región cervical izquierda, sin cambios. Vasos mediastínicos permeables, de calibre y trayecto normales. Disminución de tamaño de linfonodos paratraqueales derechos superiores y en la ventana aorto-pulmonar. Corazón de tamaño normal. Leve derrame pericárdico, sin cambios.
Impresión: Examen sin evidencias de tromboembolismo pulmonar. Menor cuantía de neumotórax derecho y de derrame pleural ipsilateral en comparación a examen previo. Fístula cutánea , sin cambios significativos. Leve derrame pericárdico.